HALLAZGOS:
Árbol traqueobronquial principal permeable. Tubo endotraqueal con el extremo distal a 14 mm de la carina. Algunas secreciones traqueales y bronquio fuente derecho. No se observan imágenes de condensación ni nódulos sospechosos. Atelectasias del segmento posterior del lóbulo superior derecho y parcial de los lóbulos inferiores. No se observa derrame pleural. Corazón de tamaño normal. No se observa derrame pericárdico. Calcificación de vasos coronarios. Grandes vasos mediastínicos permeables, dilatación de la aorta ascendente, mide 40 mm. Ateromatosis cálcica aórtica y de vasos supraaórticos. Catéter venoso central yugular derecho, con extremo distal insinuado en la vena subclavia ipsilateral. No se observa linfonodos aumentadas de tamaño. Esqueleto torácico sin lesiones de aspecto agresivo. Espondilosis dorsal.

IMPRESIÓN:
Tubo endotraqueal en posición baja. Atelectasias bilaterales. Ateromatosis aortocoronaria y de vasos supraaórticos. Dilatación aorta ascendente.